TC DE TÓRAX
HALLAZGOS: Tráquea y bronquios principales permeables. Pulmones sin focos de condensación. Mínimo enfisema sin cambios. Nódulo del lóbulo inferior derecho, mide 3 mm, sin cambios (imagen 142). Ha aparecido nódulo de 5 mm en el segmento antero medial del lóbulo inferior izquierdo (imagen 198), rodeado de tenue opacidad en vidrio esmerilado. No se identifican otros nódulos mayores de 4 mm. Pleura y pericardio sin alteraciones. Corazón de tamaño normal. Linfonodos mediastínicos e hiliares menores de 10 mm, algunos de ellos con calcificaciones. Grandes vasos mediastínicos de calibre y trayecto normales. Placas de ateroma calcificadas en aorta. Catéter venoso central con reservorio en hemitórax superior izquierdo y extremo distal en vena cava superior. No se identifican lesiones óseas destructivas. Lesión de estirpe lipomatosa escapular derecha, sin cambios.
IMPRESIÓN: Nódulo pulmonar del lóbulo inferior derecho, sin cambios. Ha aparecido nódulo en lóbulo inferior izquierdo, de naturaleza indeterminada, pudiera ser de naturaleza inflamatoria, se sugiere controlar. Ateromatosis aórtica, mínimo enfisema y lesión de estirpe lipomatosa escapular derecha sin cambios.